TC DE TÓRAX

DESCRIPCIÓN DE HALLAZGOS:
A nivel de la bifurcación de los bronquios segmentarios para lóbulo inferior derecho se identifica una imagen de condensación masiforme asociado a múltiples adenopatías con centro hipodenso que tienden a configurar conglomerados, determinando oclusión de algunos bronquios segmentarios para lóbulo inferior derecho y estenosis de la rama arterial pulmonar para segmento superior del lóbulo inferior. Se asocia atelectasia del lóbulo inferior derecho casi en su totalidad, observando en su espesor un área hipodensa de 14 mm, parcialmente definida. La lesión hiliar descrita y las adenopatías también contactan los bronquios para el lóbulo superior e interlobar, determinando estenosis de los bronquios para lóbulo medio. El resto del árbol traqueo-bronquial se encuentra permeable. Atelectasia subsegmentarias basales izquierdas. Leve derrame pleural bilateral, mayor derecha, de densidad líquida, sin signos de loculación. Pericardio sin alteraciones. Defecto de llene en ramas arteriales para el segmento basal posterior del lóbulo inferior derecho, compatible con trombo. Tronco de la arteria pulmonar de calibre normal, mide 22 mm. Cámaras cardíacas de tamaño conservado, con relación VD/VI < 1. Calcificaciones en vasos coronarios y en el plano valvular aórtico. Grandes vasos mediastínicos de trayecto y calibre normales. Extensa ateromatosis mixta de aorta y vasos supraaórticos, con placas hipodensas de superficie irregular en el arco aórtico y una de aspecto polipoideo en aorta descendente. Ateromatosis de la arteria vertebral izquierda. No se representa la arteria vertebral derecha, posiblemente por oclusión de crónica. Numerosas adenopatíasparatraqueales inferiores derechas, hiliares bilaterales y subcarinales, que miden hasta 15 mm. Pequeños linfonodos de 3 mm en cadena mamaria derecha y otro paracardíaco derecho. Secuelas de fractura de los arcos costales posteriores de la 10ª y 11ª costillas izquierdas. Cambios degenerativos de la columna dorsal. Catéter yugular derecho con extremo distal en vena cava superior. Sonda enteral cursando por el esófago torácico, con extremo distal infradiafragmático.

IMPRESIÓN DIAGNÓSTICA:
Lesión pulmonar hiliar derecha de aspecto neoplásico, que impresiona corresponder a lesión pulmonar primaria. Asocia múltiples adenopatías mediastínicas e hiliares y atelectasia casi completa del lóbulo inferior derecho. Tromboembolismo pulmonar segmentario izquierdo, sin signos de sobrecarga ventricular derecha. Leve derrame pleural bilateral, mayor a derecha. Ateromatosis aortocoronaria y de vasos supraaórticos, con placas de aspecto vulnerable en aorta descendente y signos sugerentes de oclusión crónica de la arteria vertebral derecha. Secuela de fracturas costales izquierdas.